Tomografía computada de tórax

Hallazgos:
Árbol traqueo-bronquial principal permeable. Pulmones adecuadamente insuflados, sin imágenes de nódulos sospechosos. Algunas bandas hiperdensas en el tejido adiposo subcutáneo del hemitórax izquierdo asociado a enfisema subcutáneo axilar izquierdo. No se observa signos de neumotórax ni colecciones líquidas en tejidos blandos. Focos de condensación y de vidrio esmerilado periféricos que comprometen los segmentos anterior y posterior del lóbulo superior derecho, lateral del lóbulo medio, basal anterior del lóbulo inferior derecho y lingular. Atelectasias subsegmentarias bibasales. Enfisema pulmonar paraseptal leve. Leve derrame pleural bilateral. Corazón de tamaño normal. Tronco pulmonar de calibre normal. Calcificación leve coronaria y aórtica. No se observa linfonodos mediastínicos aumentados de tamaño. Esqueleto torácico sin lesiones traumáticas ni infiltrativas evidentes.

Impresión diagnóstica:
Focos de condensación y vidrio esmerilado de predominio derecho, que pueden corresponder a focos de contusión - hemorragia pulmonar. Leve derrame pleural bilateral. Leve enfisema subcutáneo axilar izquierdo y focos contuso-hemorrágicos subcutáneos pectorales izquierdos. Leve enfisema pulmonar.